Informe de TC de tórax

Hallazgos:
Árbol traqueo bronquial principal permeable. Nódulo de 4 mm en segmento basal lateral del lóbulo inferior izquierdo (imagen 231), sin cambios. No han aparecido nuevos nódulos. No se observa focos de condensación. Leve enfisema pulmonar centrolobulillar. Superficies pleurales y pericardio sin alteraciones. Corazón de tamaño normal. Grandes vasos mediastínicos de trayecto y calibre normales. No se observa linfoma mediastínicos aumentados de tamaño. Esqueleto torácico sin lesiones traumáticas ni destructivas.

Impresión diagnóstica:
Examen sin evidencia de diseminación torácica. Leve enfisema pulmonar.